INFORME DE TC DE TÓRAX

DESCRIPCIÓN DE HALLAZGOS:
Examen limitado por artefacto de movimiento respiratorio, mayor en las bases. Árbol traqueo-bronquial principal permeable. Foco de condensación nodular de 20 x 21 mm peribroncovascular periférico, asociado a bronquiolectasias en su interior en el segmento posterior del lóbulo superior derecho (99), contacta la cisura mayor. Se identifican 3 pequeños nódulos calcificados en el lóbulo superior derecho y en la língula, benignos. Nódulo alargado sólido de 8 mm en el segmento apicoposterior de lóbulo superior izquierdo (148). Superficies pleurales y pericardio sin alteraciones. Corazón de tamaño normal. Calcificaciones en arterias coronarias. Grandes vasos mediastínicos de trayecto y calibre normales. Calcificaciones aórticas. No se observan linfonodos mediastínicos aumentados de tamaño. Hernia hiatal con fondo y parte del cuerpo gástrico ascendidos al tórax. Acuñamiento de cuerpo vertebral de L1, resto de esqueleto torácico sin lesiones de aspecto agresivo. Placa y tornillos de osteosíntesis en húmero izquierdo.

IMPRESIÓN:
Condensación nodular del lóbulo superior derecho, que puede ser de origen inflamatorio o neoplásico. Nódulo pulmonar del lóbulo superior izquierdo, de naturaleza indeterminada. Hernia hiatal. Ateromatosis aortocoronaria. Acuñamiento del cuerpo vertebral de L1.